Informe de TC de tórax
Hallazgos: Árbol tráqueo-bronquial principal permeable. No se observan imágenes de condensación. En LSI se identifican dos pequeños nódulos de 3 y 2 mm. (Imágenes 34 y 49) Corazón de tamaño normal. Placas ateromatosas a nivel de cayado aórtico, coronarias y vasos supraaórticos. Presencia de calcificaciones puntiformes a de la válvula aórtica. Grandes vasos mediastínicos de trayecto y calibre normal. El tronco de la arteria pulmonar mide 28 mm. Derrame pleural laminar derecho y leve a izquierda. Mínimo derrame pericardico. No se observa linfonodos mediastínicos aumentados de tamaño. No se observan lesiones óseas destructivas. Imagen sugerente de hemangioma a nivel de la vértebra T3. Pequeñas hernias diafragmáticas posteriores con contenido adiposo.
Impresión: Derrame pleural bilateral y mínimo derrame pericardico. Pequeños nódulos pulmonares izquierdos de naturaleza indeterminada. Ateromatosis aortica, coronaria y de vasos supraaórticos